TC de tórax

Hallazgos:
Traquea y bronquios principales permeables sin defectos endoluminales ni salientes de perfil. Se observa defecto de llene parcial en bifurcación de arteria pulmonar derecha con extensión a arteria para el lóbulo superior e interlobar. A izquierda hay un defecto de llene parcial en arteria para el lóbulo inferior. Calibre del tronco de la arteria pulmonar aumentado de calibre mide 3,4 cm. La relación entre el diámetro del ventrículo derecho y el ventrículo izquierdo es menor a 1. Moderado derrame pleural bilateral mayor a derecha, asociado a atelectasias pasivas del parénquima adyacente. Campos pulmonares adecuadamente expandidos. No se observan focos de condensación pulmonar. Pequeños nódulos de 2mm en segmento lateral lóbulo medio y de 4mm en segmento posterior de lóbulo superior derecho. Nódulo calcificado de 2mm en segmento apico-posteror de lóbulo superior y de 3mm en segmento superior de lóbulo inferior izquierdo. El calibre de las arterias bronquiales se encuentra dentro de lo normal. Adenopatias mediastínicas pretraqueales y precarinales de hasta 13 mm de diámetro.

Impresión diagnóstica:
Signos de tromboembolismo pulmonar bilateral según lo descrito asociado a algunos signos de hipertensión pulmonar y sin signos de sobrecarga del ventrículo derecho. Moderado derrame pleural bilateral. Pequeños nódulos pulmonares bilaterales menores de 5 mm que se sugiere controlar. Adenopatias mediastínicas